Descripción de hallazgos: Tráquea y bronquios permeables, de calibre conservado. Parénquima pulmonar de estructura normal, sin focos de condensación ni nódulos. Opacidades lineales de aspecto atelectásico basal posterior bilateral. No se observa derrame pleural. Grandes vasos de trayecto y calibre conservado. Ateroesclerosis aórtica y de arterias coronarias. Corazón de tamaño normal. Pericardio sin alteraciones. Linfonodos hiliares y mediastínicos normales. Glándula tiroides de estructura levemente heterogénea. Cálculos vesiculares parcialmente calcificados de hasta 11 mm de diámetro.
Impresión diagnóstica: Sin evidencias de diseminación secundaria en el tórax. Ateroesclerosis aórtica y de arterias coronarias.